Hallazgos:
Árbol traqueo-bronquial principal permeable, con secreciones en tráquea. Atelectasias bibasales y en la língula. No se observan nódulos sospechosos. No se observa derrame pleural ni pericárdico. Ascenso del hemidiafragma izquierdo. Corazón de tamaño normal. Grandes vasos mediastínicos de trayecto y calibre normales. El tronco de la arteria pulmonar mide 28 mm. No se observan linfonodos mediastínicos aumentados de tamaño. Cambios degenerativos en columna dorsal.

Impresión:
Atelectasias bibasales y en língula.